Hallazgos: Examen con artefacto de movimiento, en estas condiciones: Árbol traqueo-bronquial principal permeable. Áreas de vidrio esmerilado basales derechas con un pequeño foco de condensación en el segmento lateral. Identifican nódulos pulmonares sospechosos. Leve engrosamiento liso del intersticio axial y periférico, asociado a vidrio esmerilado perihiliar bilateral. No se observa derrame pleural. Corazón aumentado de tamaño. Calcificación del anillo mitral. No se observa derrame pericárdico. Tronco arterial pulmonar aumentado de calibre, mide 32 mm. Dilatación de arterias bronquiales, que emergen desde la arteria subclavia izquierda proximal y del arco aórtico, con dos aneurismas, de 12 y 8 mm, en la región paratraqueal inferior izquierda, sin cambios .Restante vasos mediastínicos de calibre y trayecto conservado. No se observan adenopatías mediastínicas. Esqueleto torácico sin lesiones destructivas. Catéter yugular derecho con extremo distal en aurícula derecha.
Impresión diagnóstica: Pequeño foco de condensación con áreas de vidrio esmerilado basales derechas, en contexto de proceso inflamatorio - infeccioso. Signos de congestión pulmonar. Cardiomegalia. Dilatación y aneurismas de arterias bronquiales y signos de hipertensión pulmonar, sin cambios.